Antecedentes:
Singulto en estudio.

Descripción de hallazgos:
Tráquea y bronquios permeables, de calibre conservado. Parénquima pulmonar sin focos de condensación ni nódulos sospechosos. No se observa derrame o engrosamiento pleural. Aorta torácica y arteria pulmonar de calibre conservado. Placas de ateroma en la pared aórtica Corazón de tamaño normal. No se observan adenopatías hiliares o mediastínicas. Esófago de grosor normal. Diafragma en adecuada posición y de grosor conservado. Estructura ósea sin lesiones destructivas o infiltrativas. Pequeña lesión de aspecto lipomatoso en la pared torácica derecha de 16 mm, adyacente a superficie costal.

Impresión diagnóstica:
Examen sin hallazgos significativos.